INFORME DE TC DE TÓRAX
HALLAZGOS: Árbol traqueo-bronquial principal permeable. Pulmones adecuadamente insuflados, sin imágenes de condensación ni nódulos sospechosos. Superficies pleurales y pericardio sin alteraciones. Corazón de tamaño normal. Grandes vasos mediastínicos de trayecto y calibre normales. Como variante anatómica se observa arteria subclavia derecha aberrante. Finas calcificaciones parietales en la raíz aórtica y aorta descendente. No se observan linfonodos mediastínicos aumentados de tamaño. Esqueleto torácico sin lesiones traumáticas ni infiltrativas evidentes. Pequeños calcificación densa de 4 mm en la cola pancreática, inespecífica. Nódulo hipodenso exofítico derecho de aspecto quístico de 10 mm.
IMPRESIÓN: Leve ateromatosis aórtica. Resto sin hallazgos significativos.